TOMOGRAFÍA COMPUTADA DE TÓRAX
DESCRIPCIÓN DE HALLAZGOS: Examen técnicamente adecuado, con buena opacificación de la arteria pulmonar y sus ramas. No se observa defectos de llene en el árbol arterial pulmonar que sugieran trombos. Tronco de la arteria pulmonar de 29 mm. Grandes vasos mediastínicos de calibre normal. Placas ateromatosas calcificadas en arco aórtico y porción descendente, arteria subclavia izquierda y origen de la carótida común derecha. Corazón aumentado de tamaño a expensas de cámaras izquierdas, con relación VD/VI < 1. No se observan linfonodos mediastínicos aumentados de tamaño. Superficies pleurales y pericardio sin alteraciones. Árbol traqueo-bronquial principal permeable, con engrosamiento difuso las paredes bronquiales. Pulmones sin imágenes de condensación. Atelectasias en banda en el segmento anterior del lóbulo superior derecho y língula. Algunas imágenes quísticas aéreas aisladas. Algunos nódulos pulmonares sólidos, el de mayor tamaño subpleural de 5 mm en el segmento basal lateral del lóbulo inferior derecho (imagen 219). Otros nódulos subpleurales menores de 3 mm en los segmentos anterior del lóbulo superior derecho (imagen 156) y basal anteromedial del lóbulo inferior izquierdo (imagen 229) respectivamente. Nódulo sólido de 3mm en lóbulo superior izquierdo (imagen 120). Menor densidad difusa del esqueleto óseo torácico, sin lesiones infiltrativas evidentes.
IMPRESIÓN: Examen sin evidencias de tromboembolismo pulmonar. Nódulos pulmonares bilaterales, que dado antecedentes son de naturaleza indeterminada. Ateromatosis aórtica y de vasos supraaórticos. Cardiomegalia.